INFORME DE TC DE TÓRAX
HALLAZGOS: Árbol traqueo bronquial principal permeable. Pulmones adecuadamente insuflados, sin focos de condensación ni nódulos sospechosos. No se observa derrame pleural ni pericárdico. No se identifica neumotórax. Corazón de tamaño normales. Grandes vasos mediastínicos de trayecto y calibre normales. No se observan linfonodos mediastínicos aumentado de tamaño. No se observan lesiones óseas traumáticas ni destructivas. Solución de continuidad de la epidermis para esternal izquierda a la altura del sexto espacio intercostal asociada a cambios inflamatorios en el tejido celular subcutáneo subyacente y a enfisema de partes blandas sobre y bajo el plano muscular del recto abdominal izquierdo. Pleura y peritoneo parietal indemnes.
IMPRESIÓN: Solución de continuidad de la epidermis para esternal izquierdo, asociado a cambios inflamatorios y enfisema de partes blandas.